HALLAZGOS:
Árbol Traqueo-bronquial principal permeable. No se observan imágenes de condensación ni nódulos sospechosos. Superficie pleural y pericardio sin alteraciones. Grandes vasos mediastínicos de calibre y trayecto normales. Corazón de tamaño normal. No se identifican linfonodos mediastínicos ni axilares aumentados de tamaño. Imagen esclerótica en 5º arco costal derecho, sin elementos categóricos de agresividad y difícil de caracterizar por su pequeño tamaño. Resto del esqueleto torácico sin lesiones infiltrativas ni destructivas.

IMPRESIÓN DIAGNÓSTICA:
Imagen esclerótica en quinto arco costal derecho, de naturaleza indeterminada. Resto del estudio sin hallazgos patológicos.